Hallazgos:
Árbol traqueo-bronquial principal permeable, con algunas secreciones en tráquea distal, que se eliminan en las adquisiciones post tos. Pulmones adecuadamente insuflados, sin imágenes de condensación ni nódulos. Atelectasia pasiva del segmento medial del lóbulo medio, secundario a compresión extrínseca por un quiste pericárdico derecho, de 12 cm de eje mayor. Atelectasias subsegmentarias bibasales. No se observa derrame pleural ni pericárdico. Corazón de tamaño normal. Marcapaso en pared torácica izquierda con electrodos en aurícula y ventrículo derechos. Aorta elongada, resto de grandes vasos mediastínicos de trayecto y calibre normales. El tronco de la arteria pulmonar mide 28mm. Placas de ateroma calcificadas aorto-coronarias, con compromiso de arteria subclavia izquierda. No se observan linfonodos mediastínicos aumentados de tamaño. Diafragmas bien posicionados. Cambios degenerativos en columna dorsal.

Impresión diagnóstica:
Quiste pericárdico derecho. Ateromatosis aorto-coronaria.